INFORME DE TC DE TÓRAX

HALLAZGOS:
Tráquea y bronquios principales permeables. No se identifica focos de condensación en el parénquima pulmonar. Bandas atelectásicas subsegmentarias en ambas bases pulmonares. No se identifica imágenes de neumotórax ni derrame pleural. Aorta y grandes vasos permeables. Corazón de tamaño conservado. No se identifica derrame pericárdico. No se observa adenopatías mediastínicas mayores de 10 mm de diámetro. Fractura angulada del octavo arco anterior costal derecho, de aspecto secuelar. No se identifica otras lesiones óseas traumáticas en este estudio.

IMPRESIÓN DIAGNÓSTICA:
Fractura del octavo arco anterior costal derecho, de aspecto secuelar.